Informe de TC de tórax

Hallazgos:
Arbol traqueo-bronquial principal permeable. Impactacion mucosa en bronquios distales del LM, asociado a bronquiolitis a distal. Pulmones adecuadamente insuflados. Bandas parenquimatosas retractiles en lóbulos superiores, cicatrizales. No se observan imágenes de condensación ni nódulos. Pericardio sin alteraciones. Corazón de tamaño normal. Grandes vasos mediastínicos de trayecto y calibre normales. No se observan linfonodos mediastínicos aumentados de tamaño. Esqueleto torácico sin lesiones.

Impresión:
Foco de bronquiolitis del LM.